Tomografía computada de tórax
Hallazgos: Tubo endotraqueal bien posicionado. Árbol traqueo-bronquial principal permeable, con secreciones a nivel de tráquea. Se han resuelto las atelectasias lobares inferiores, persistiendo algunas atelectasias subsegmentarias y tenue vidrio esmerilado residuales. No observo nódulos pulmonares de aspecto sospechoso. Pequeño quiste aéreo subpleural en el lóbulo superior izquierdo, inespecífico. Leve derrame pleural bilateral mayor a derecha, similar a estudio previo. Corazón de tamaño normal. Grandes vasos mediastínicos de trayecto y calibra normal. Tronco de la arteria pulmonar mide 28 mm. No observo linfonodos mediastínicos mayores a 10 mm. Esqueleto sin lesiones traumáticas ni destructivas. Catéter venoso subclavio izquierdo, con extremo distal en vena innominada. Sonda de alimentación con extremo distal en estomago.
Impresión diagnóstica: Resolución de las atelectasias lobares inferiores. Leve derrame pleural bilateral.